Descripción de hallazgos:
Vía aérea principal permeable, con leve engrosamiento de las paredes bronquiales y algunas bronquiectasias cilíndricas en el lóbulo inferior izquierdo. Disminución de la densidad del parénquima en relación a las bronquiectasias visualizadas. No se observa imágenes de condensación. No se identifica derrame pleural ni neumotórax. Grandes vasos mediastínicos de trayecto y calibre conservados. Extensas placas ateromatosas parcialmente calcificadas en aorta y troncos principales, de superficie irregular en este estudio no contrastado. Saliente del perfil posterior en la aorta torácica distal. Corazón de tamaño normal, con extensas calcificaciones en arterias coronarias y en planos valvulares aórtico y mitral. No se observa linfonodos mediastínicos mayores de 10 mm. Hernia diafragmática posterior bilaterales con contenido adiposo. Estómago no distendido, cuya pared presenta densidad de tejido adiposo en forma difusa.

Impresión:
Ateromatosis cálcica de aorta, troncos principales y arterias coronarias. Bronquiectasias del lóbulo inferior izquierdo y algunos signos de bronquiolitis obliterativa. Hernia diafragmática posterior bilateral. Lipomatosis de la pared gástrica, inespecífica. Correlacionar con antecedentes clínicos.